Informe de TC de tórax

Descripción de hallazgos:
Árbol tráqueo-bronquial principal permeable. Grandes vasos mediastínicos de trayecto y calibre normal. Nódulo de 7 mm en el segmento medial del lobulo medio No se observa derrame pleural. No se observa linfonodos mediastínicos aumentados de tamaño. Corazón de tamaño normal. Numerosas lesiones blásticas en cuerpos vertebrales, costillas y esternon.

Impresión diagnóstica:
Nódulo de naturaleza indeterminada en el lobulo medio. Lesiones blásticas en cuerpos vertebrales, costilla y esternon.